Informe de TC de tórax
Hallazgos: Árbol traqueo-bronquial principal permeable. Algunas bronquiectasias cilíndricas en los lóbulos inferiores. Artefacto por movimiento respiratorio, que degrada la calidad de la imagen. No se observa focos de condensación. Tenue vidrio esmerilado y engrosamiento septal periférico en los lóbulos inferiores. No se identifica nódulos sospechosos ni derrame pleural. Nódulos completamente calcificados en el lóbulo inferior izquierdo, benignos. Grandes vasos del mediastino permeables y de calibre conservado. Placas de ateroma parcialmente calcificadas aórticas, algunas ulceradas en la aorta descendente. Corazón de tamaño normal. No se observa derrame pericárdico. No se identifica adenopatías mediastínicas. Algunos linfonodos calcificados hiliares izquierdos. Esqueleto torácico sin lesiones destructivas. Nódulos de estirpe lipomatosa en el espesor del músculo recto abdominal derecho y en el músculo subescapular derecho. Pequeñas calcificaciones en los músculos del hombro derecho.
Impresión diagnóstica: Pequeñas bronquiectasias bibasales. Ateromatosis aórtica.